TC de tórax

Hallazgos:
Adecuado contraste de la arteria pulmonar y sus ramas, sin identificarse defectos de llene sugerentes de trombos. Tronco de la arteria pulmonar de calibre normal. Corazón de tamaño normal, no se observa derrame pericárdico. Aorta torácica permeable de calibre normal. No se observaron adenopatías. Líquido pleural laminar izquierdo. Vía aérea principal permeable. No se observa focos de condensación ni nódulos pulmonares de carácter sospechoso. Bandas atelectásicas bibasales. Catéter de diálisis yugular derecho con extremo distal en aurícula derecha. Leve aumento de volumen y densidad, con algunas burbujas de gas, en las partes blandas de la región cervical inferior derecha, en relación a sitio de acceso del catéter. Fractura con signos de consolidación en evolución del tercer arco costal anterior derecho, casi a nivel de la unión costocondral, sin desplazamiento de los segmentos óseos. No se observa lesiones óseas de carácter agresivo. Alteración difusa leve de la densidad ósea, posiblemente en contexto de nefropatía crónica. Riñones disminuidos de tamaño y grosor parenquimatoso, con quistes bilaterales. Medio de contraste hiperdenso en el lumen vesicular y en el colon transverso.

Impresión diagnóstica:
Sin evidencia de tromboembolismo pulmonar. Fractura costal anterior derecha, no desplazada.